Tomografía computada de tórax
Descripción de hallazgos: Artefactos de movimiento. Árbol traqueo-bronquial principal permeable. Pulmones adecuadamente insuflados, sin imágenes de condensación ni nódulos mayores de 3 mm. Imagen quística de 8 mm en el segmento basal medial del LID, inespecífica. Superficies pleurales y pericardio sin alteraciones. Corazón de tamaño normal. Grandes vasos mediastínicos de trayecto y calibre normales. No se observan linfonodos mediastínicos aumentados de tamaño. Esqueleto torácico sin lesiones traumáticas ni infiltrativas evidentes. En imágenes de abdomen superior se observa esteatosis hepática.
Impresión: Examen sin evidencias de lesión en esófago torácico por este método de estudio. Esteatosis hepática.